DESCRIPCIÓN DE HALLAZGOS:
Vía aérea principal permeable. Se observan múltiples nódulos pulmonares, a derecha, las de mayor tamaño son en el lóbulo superior de 12 mm cavitado y de 18 mm especulado, en el lóbulo inferior se observan dos cavitados de 16 y 17 y uno especulado de 21 mm a izquierda, el de mayor tamaño un nódulo paracisural que mide 14 mm y otros pequeños nódulos cavitados en segmento superior del lóbulo inferior, en el lóbulo superior. Leve engrosamiento septal simetrico de predominio apical, con engrosamiento de cisuras que impresionan edema intersticial. Atelectasias bibasales laminares y algunas bandas atelectásicas en lóbulos inferiores. Leve enfisema centrolobulillar. Leve derrame pleural bilateral. Grandes vasos mediastínicos de tamaño y calibre conservado. Ateromatosis parcialmente calcificada en arco aórtico. Corazón de tamaño normal. Leve derrame pericárdico. Algunos linfonodos en ventana aorto pulmonar y subcarinales, a este nivel son heterogéneos y miden hasta 15 mm, compatibles con adenopatías mediastínicas. Densidad heterogénea y algunos focos escleróticos de cuerpos vertebrales, inespecífico.

IMPRESIÓN:
Múltiples nódulos pulmonares bilaterales, algunos de ellos cavitados, sugerentes de implantes secundarios de primario conocido. Leve derrame pleural bilateral. Atelectasias bibasales de aspecto pasivas. Signos de edema pulmonar intersticial. Adenopatías mediastínicas. Leve derrame pericárdico. Las alteraciones de densidad en cuerpos vertebrales se sugiere estudio dirigido.